Tomografía computada de tórax
Hallazgos: Tráquea y bronquios principales permeables y de calibre normal. En el parénquima pulmonar se observa un patrón intersticial de aspecto reticular, difuso, caracterizado por la presencia de opacidades lineales irregulares subpleurales y algunas áreas escasas de panalización, mas destacado en segmentos posteriores de los lóbulos inferiores. También se observan algunas bronquiectasias por tracción. No se visualizan opacidades de relleno alveolar, vidrio esmerilado ni atrapamiento aéreo. En el lóbulo superior izquierdo se observa un pequeño nódulo no calcificado de 2 mm. y en el lóbulo medio se observa un nódulo subpleural de 6 mm. Grandes vasos de morfología normal. El tronco de la arteria pulmonar se encuentra en el límite normal superior (3 cm.). Ateromatosis aórtica. Corazón de tamaño normal. Linfonodos mediastínicos de tamaño y estructura conservada.
Impresión diagnóstica: Enfermedad pulmonar intersticial con signos de fibrosis. Al comparar los cortes inferiores de TAC de abdomen del año 2008, no impresiona existir progresión significativa. Pequeños nódulos pulmonares de aspecto tomográfico indeterminado.